HALLAZGOS: Se logra adecuado contraste a nivel de arteria pulmonar y ramas segmentarias. No se observan defectos de llene sugerentes de trombos. Arteria pulmonar a nivel de la bifurcación de calibre normal, con un diámetro de 24 mm. Cámaras cardiacas de tamaño normal, sin desviación de septo y con relación VD/VI de 1. Árbol tráqueo-bronquial principal permeable. Grandes vasos mediastínicos de trayecto y calibre normal. Fina placa no calcificada, lisa, en arco aórtico. Pulmones bien insuflados, sin imágenes de condensación ni nódulos. Leve enfisema paraseptal bilateral de predominio en los lóbulos superiores. No se observa derrame pleural. Se observan adenopatías mediastínicas subcarinales, subaortico y en hilio izquierdo de hasta 12mm. Cortes abdominales muestran disminución de la densidad del higado.
IMPRESIÓN DIAGNÓSTICA: Examen negativo para tromboembolismo pulmonar. Escasas adenopatías mediastínicas de aspecto indeterminado. Leve enfisema paraseptal bilateral. Esteatosis hepática.